TC de tórax
Hallazgos: Cambios postquirúrgicos de lobectomía media. Atelectasia parcial crónica del lóbulo superior derecho. Nódulos pulmonares peribroncovasculares en lóbulo superior derecho de 9 y 7 mm en la actualidad, siendo previamente de 8 y 5 mm (imagen 102 y 115). Se ha agregado nódulo de 8 mm subpleural en mismo lóbulo (imagen 108). Leve enfisema centrolobulillar y paraseptal Retículo subpleural bilbasal, con bronquiolectasias por tracción y un foco panalización en el lóbulo inferior derecho, sin cambios. Derrame pleural laminar derecho no visible en estudio previo. Han aparecido pequeños linfonodos hiliares derechos de 9 mm. No se han agregado adenopatías en mediastino. Linfonodos calcificados, sin variación. Corazón con dilatación ventricular izquierda, sin cambios. Ateromatosis aortocoronaria. Arteria pulmonar de calibre normal. Prominencia arterias bronquiales que se dirigen hacia el pulmón derecho. Catéter de quimioterapia sin cambios, con extremo distal en vena cava superior. No se han agregado lesiones óseas destructivas.
Impresión diagnóstica: Aparición de un nódulo y leve incremento de tamaño de dos nódulos del lóbulo superior derecho Pequeñas adenopatías hiliares derechas. Derrame pleural laminar derecho no visible en estudio previo. Enfisema pulmonar. Ateromatosis aortocoronaria. Enfermedad pulmonar difusa fibrosante con patrón de UIP, estable. Dilatación ventricular izquierda.